Informe de TC de tórax
Hallazgos: Silueta cardíaca aumentada de tamaño. Grandes vasos mediastínicos de calibre y trayecto normal, moderada calcificación de la aorta y arterias coronarias. Leve derrame pericárdico. Derrame pleural izquierdo laminar. Valoración del parénquima pulmonar limitada por adquisición en espiración y artefacto de movimiento respiratorio, en esta condiciones no se reconoce nódulos o masas sospechosos. Nódulos de menos de 5 mm en ambos lóbulos superiores (imagen 63, 58,54, 50) de aspecto indeterminado. No se demostró lesiones óseas sospechosas.
Impresión diagnóstica: Discreta cardiomegalia, mínimo derrame pleural y pericárdico. Ateromatosis aórtica. Pequeños nódulos pulmonares de aspecto indeterminado.